Tomografía computada de tórax

Hallazgos:
Árbol traqueo-bronquial principal permeable. Pulmones adecuadamente insuflados. Numerosos focos pulmonares en vidrio esmerilado de distribución periférica y algunas bandas subpleurales, en ambos lóbulos inferiores y en el lóbulo medio. Superficies pleurales y pericardio sin alteraciones. Corazón de tamaño normal. Grandes vasos mediastínicos de trayecto y calibre normales. No se observan linfonodos mediastínicos aumentados de tamaño. Esqueleto torácico sin lesiones.

Impresión diagnóstica:
Hallazgos altamente sugerentes de neumonía COVID-19.